TC de tórax
Hallazgos: Se logra adecuado contraste a nivel de arteria pulmonar y ramas segmentarias. No se observan defectos de llene sugerentes de trombos en ramas principales y segmentarias de la arteria pulmonar. Arteria pulmonar a nivel de la bifurcación de calibre normal, mide 22 mm de diámetro. Resto de grandes vasos mediastínicos de calibre conservado. Cámaras cardiacas de tamaño normal, sin desviación de septo y con relación VD/VI menor a 1. Calcificaciones en arterias coronarias. Árbol tráqueo-bronquial principal permeable. Atelectasias subsegmentarias en los lóbulos inferiores, lóbulo medio y língula. Pulmones sin imágenes de condensación ni nódulos mayores de 4 mm. No se observa derrame pleural. No se observa linfonodos mediastínicos aumentados de tamaño. Barras con tornillos de fijación y canastillo metálico en columna dorso lumbar, que limitan la evaluación a este nivel.
Impresión: Examen sin evidencia de tromboembolismo pulmonar. Ateromatosis cálcica en arterias coronarias.